INFORME DE TC DE TÓRAX
DESCRIPCIÓN DE HALLAZGOS: Aorta torácica de calibre y trayecto conservados en todos sus segmentos. No se observa hematomas parietales ni flap de disección. Medidas de la aorta: Segmento Medida (mm) Anillo valvular aórtico 24 x 19 Porción sinusal 28 X 26 X 25 Unión sino-tubular 25 X 23 Aorta ascendente proximal 28 X 29 Aorta ascendente distal 28 X 28 Arco aórtico transverso 25 X 27 Arco aórtico distal 22 x 22 Istmo 21 x 22 Aorta descendente 20 x 21 Origen común de la arteria carótida común derecha y del tronco de braquio-cefálico derecho. Tronco de la arteria pulmonar de 23 mm de diámetro. No se observan defectos de llene en árbol arterial principal. Corazón de tamaño normal. Linfonodos mediastínicos de tamaño normal. Pericardio sin alteraciones. No se observa derrame pleural. Árbol traqueo-bronquial principal permeable. Pulmones adecuadamente insuflados, sin imágenes de condensación ni nódulos sospechosos. Esqueleto torácico sin lesiones infiltrativas ni destructivas. Cambios degenerativos en columna torácica baja.
IMPRESIÓN: Examen sin hallazgos patológicos.